Tomografía computada de tórax

Hallazgos:
Árbol traqueo-bronquial principal permeable. Pulmones adecuadamente insuflados, sin imágenes de condensación. Focos de vidrio esmerilado parcheado de predominio basal y periférico a derecha. opacidades micronodulares centrolobulillares bilaterales de predominio periférico asociado a algunas imágenes lineales con morfología normal en brote. Superficies pleurales y pericardio sin alteraciones. Corazón de tamaño normal. Masa mediastínica superior retro traqueal y para esofágica derecha de aproximadamente 102 x 83 x 73 mm en sus diámetros principales y longitudinal, transverso y anteroposterior, que se extiende por cefálico desde el borde posterior del lóbulo tiroideo derecho y por caudal hasta la carina; que ha aumentado de tamaño respecto a estudio previo. Desplaza levemente, sin comprimir, la tráquea en su tercio superior y las estructuras vasculares adyacentes. Realza de forma heterogénea con el medio de contraste Grandes vasos mediastínicos de trayecto y calibre normales. Tenue ateromatosis del cayado aórtico de la aorta descendente. No se observan linfonodos mediastínicos aumentados de tamaño. Nódulo tiroideo derecho de 12 mm. Cambios degenerativos multisegmentarios la columna dorsal.

Impresión:
Masa mediastínica de aspecto no agresivo, que ha aumentado de tamaño respecto a estudio previo. Se debe considerar lesión de origen angiomatosa. Signos de bronquiolitis bilateral, inespecífica. Focos de vidrio esmerilado parcheados basales derechos, inespecíficos. Nódulo tiroideo derecho. Tenue ateromatosis aórtica.